Tomografía computada de tórax
Hallazgos: Contrate hidrosoluble administrado por vía oral opacifica fístula cervical conocida, con un trayecto que tiene contenido hidroaéreo y cambios inflamatorios, y posteriormente continúan por el asa ascendida en el mediastino anterior, sin opacificar la colección del espacio retrotraqueal, el cual respecto a estudio previo presenta menor tamaño y menor contenido aéreo. No se observan nuevas colecciones ni cambios inflamatorios difusos mediastínico. Derrame pleural bilateral de moderada cuantía, similar a estudio previo. Drenaje multi propósito en seno costofrénico derecho asociado a burbujas de gas en espacio pleural derecho cual presenta realce lineal difuso de la pleura. Se retirado tubo pleural derecho, enfisema de la parte blandas en pared torácica derecha sin cambios significativos. Tráquea y grandes bronquios permeables, pulmones parcialmente insuflados con opacidades lineales engrosamiento de septos interlobulillares, especialmente en el lóbulo inferior derecho. Adenopatía hipodensa del hilio pulmonar derecho de 10 mm, no observo adenopatías mediastínicas. No observo lesión ósea destructiva.
Impresión: Disminución de la representación de trayecto fistuloso hacia el espacio retrotraqueal con menor contenido de gas a este nivel. Derrame pleural bilateral con signos de organización a derecha, en similar cuantía en estudio previo. Adenopatía hiliar derecha.